TC DE TÓRAX

HALLAZGOS:
Arbol traqueo bronquial principal permeable. Pulmones adecuadamente insuflados, no presentan condensaciones. Nódulo sólido de 5mm ubicado en el segmento basal lateral del lóbulo inferior derecho (imagen 241), sin cambios. Pequeñas opacidades nodulares subsólidas de predominio derecho, de hasta 5 mm, sin cambios significativos. No se evidencia derrame pleural ni pericárdico. Aumento de la densidad de la grasa mediastínica prevertebral, en menor cuantía respecto a exámen previo. No se identifica linfonodos mediastínicos aumentados de tamaño.. Corazón de tamaño normal. Pequeños linfonodos mediastínicos sin cambios significativos, menores de 10 mm. Esqueleto óseo sin alteraciones.

IMPRESIÓN:
Nódulo sólido del lóbulo inferior derecho estable.